Informe de TC de tórax

Hallazgos:
Árbol traqueo-bronquial principal permeable. Leve engrosamiento bronquial bilateral. No se observan imágenes de condensación ni nódulos sospechosos. Superficies pleurales y pericardio sin alteraciones. Corazón de tamaño normal. Tronco de la arteria pulmonar dilatado hasta 34 mm, asociado a línea dilatación de sus ramas segmentarias. El resto de los grandes vasos mediastínicos presentan calibre normal. No se observan linfonodos mediastínicos aumentados de tamaño. Lesión hipodensa postero-inferior del cuerpo vertebral de D6 que mide 8 mm. Calcificación en el lóbulo tiroideo derecho. Espondilosis dorsal multisegmentaria.

Impresión:
Aumento de calibre de la arteria pulmonar que puede estar en contexto de hipertensión pulmonar. Pequeña imagen hipodensa en el cuerpo vertebral D6, inespecífica.